Informe de TC de tórax

Hallazgos:
Árbol traqueobronquial principal permeable. No se observan imágenes de condensación. Nódulo subpleural de 3 mm en segmento posterior del lóbulo inferior izquierdo (imagen 93) compatible con linfonodo. Superficies pleurales y pericardio sin alteraciones. Superficies pleurales y pericardio sin alteraciones. Corazón de tamaño normal. Grandes vasos mediastínicos calibre normales. Como variante anatómica arteria subclavia izquierda con emerge desde tronco braquiocefálico derecho. Ateromatosis calcificada de la aorta descendente. Signos de espondilosis dorsal.

Impresión diagnóstica:
Examen sin evidencia de lesión neoplásica primaria o secundaria en el tórax. Ateromatosis cálcica de la aorta.